INFORME DE TC DE TÓRAX

DESCRIPCIÓN DE HALLAZGOS:
Árbol traqueo-bronquial principal permeable. Pulmones adecuadamente insuflados, sin imágenes de condensación. Nódulo pulmonar sólido de 3mm en segmento basal medial derecho. Múltiples nódulos centrolobulillares bilaterales con densidad en vidrio esmerilado, menores de 3mm. Tenue engrosamiento pleural basal posterior izquierdo, menor de 5mm de espesor. Resto de superficies pleurales y pericardio sin alteraciones. Corazón de tamaño normal. Grandes vasos mediastínicos de trayecto y calibre normales. El tronco de la arteria pulmonar mide 22 No se observan linfonodos mediastínicos aumentados de tamaño. Fracturas costales derechas de la 5 a la 10 costilla, con signos de consolidación en evolución. Calcificación tiroidea izquierda.

IMPRESIÓN:
Examen sin hallazgos sugerentes de neumonia. Fracturas costales derechas.